TC de tórax
Hallazgos: Tubo traqueal a 15 mm de la carina, en situación baja. Vía aérea central principal permeable. Engrosamiento bronquial difuso e imágenes de impactación mucosa. Lesión central con densidad de partes blandas, de realce heterogéneo y bordes irregulares, que compromete el hilio para lóbulo inferior izquierdo y se localiza aproximadamente a nivel de la bifurcación de los segmentos basales. Esta lesión mide aproximadamente 30 x 19 mm en sus ejes axiales principales, contacta las estructuras vasculares pulmonares arteriales y venosas del lóbulo inferior, infiltra y amputa el bronquio lobar y muestra extensión endobronquial hacia el segmento basal posterior. Se asocia la presencia de adenopatías hiliares bilaterales, paratraqueales inferiores izquierdas, subcarinales y un conglomerado adenopático hiliar derecho de mayor tamaño que mide 23 x 16 mm. Este último infiltra la rama de la arteria pulmonar para el lóbulo superior derecho e impresiona insinuarse hacía su lumen. Se identifican además otros defectos de llene en el segmento anterior del lóbulo superior izquierdo. Leve enfisema pulmonar centroacinar y paraseptal. Opacidad nodular en segmento basal posterior del lóbulo inferior derecho de 17 mm y de bordes irregulares. No se observan focos de condensación. Corazón de tamaño normal. Adecuada relación del VD / VI. Tronco de la arteria pulmonar de calibre normal, mide 22mm. Aorta torácica de calibre normal, con ateromatosis mixta leve. Placas calcificadas en troncos vasculares supraaórticos. No se observa derrame pleural ni pericárdico. Esqueleto torácico sin lesiones infiltrativas evidentes. Sonda enteral avanzada al abdomen. Vía venosa central derecha con extremo distal en vena cava superior.
Impresión: Lesión masiforme hiliar izquierda asociada a adenopatías y compromiso broncovascular de aspecto neoplásico, posiblemente un primario pulmonar (considerar neoplasia de células pequeñas). Tromboembolismo pulmonar en lóbulo superior derecho y segmentario del lóbulo superior izquierdo, pudieran ser de origen neoplásico. No se asocian signos sugerentes de sobrecarga ventricular derecha. Nódulo pulmonar en segmento basal posterior del lóbulo inferior derecho, de naturaleza indeterminada. Enfisema pulmonar leve. Ateromatosis aórtica y de vasos supraaórticos.